Informe de TC de tórax
ANTECEDENTES CLÍNICOS: Ca pulmonar etapa IV. Se observa condensación con componente atelectásico de todo el lóbulo superior derecho, cuyo borde es recto y bien definido. Los bronquios en el espesor de este lóbulo están permeables, dilatados y distorsionados. El bronquio lobar superior derecho se observa permeable. En el espesor de esta condensación se observa una cavidad de 2,4 cm de diámetro. Imágenes de enfisema en ambos pulmones de distribución predominante en los lóbulos superiores. También se observa condensación con componente atelectásico del segmento superior del lóbulo inferior derecho. La imagen de cavidad del lóbulo superior derecho se extiende hasta este segmento. Adenopatía paratraqueal derecha de aproximadamente 2 cm de diámetro. Vena cava permeable. Discreto engrosamiento pericárdico. Cámaras cardíacas de tamaño normal. Catéter de quimioterapia con su extremo distal en vena cava superior.
Impresión: Imágenes compatibles con secuelas de neumonitis actínica del lóbulo superior derecho y segmento superior del lóbulo inferior derecho con imagen excavada en su interior. Adenapatia paratraqueal derecha. No se observa variaciones significativas con respecto a tomografía computada previa de otro centro.